HALLAZGOS:
Arbol traqueobronquial principal permeable. Extenso derrame pleural derecho, leve derrame pleural izquierdo. Condensación prácticamente global del lóbulo inferior derecho, rescatando sólo el segmento basal anterior y parte del segmento superior. Focos parcheados de condensación y áreas de vidrio esmerilado en ambos lóbulos superiores y en lóbulo inferior izquierdo. Linfonodos mediastínicos discretamente aumentados de tamaño. Calcificaciones parietales aórticas. Cámaras cardiacas de tamaño normal. Calcificaciones en arterias coronarias.

IMPRESIÓN DIAGNÓSTICA:
Imágenes compatibles con neumonia multifocal.